Tomografía computada de tórax
Hallazgos: Tráquea y bronquios permeables y de calibre conservado. Pequeño nódulo de 3 mm en el segmento anterior del lóbulo superior izquierdo. Granuloma calcificado en el lóbulo inferior derecho. Superficies pleurales normales. Grandes vasos de configuración y calibre normal. Corazón de tamaño normal. Pericardio sin alteraciones. Linfonodos mediastínicos normales.
Impresión diagnóstica: Pequeño nódulo pulmonar izquierdo de naturaleza indeterminada.